TC de tórax
Descripción de hallazgos: Tráquea y bronquios principales permeables. Nódulo sólido de 4 mm (IMG 103) en el segmento basal anteromedial del lóbulo inferior izquierdo sin cambios en comparación con el examen previo. También se observa un nódulo de 3 mm (IMG 113) en el segmento basal lateral del lóbulo inferior derecho, sin cambios en comparación con examen previo. No se observan condensaciones. Superficies pleurales lisas. Corazón de tamaño normal. Pericardio sin alteraciones. Grandes vasos mediastínicos de calibre conservado, permeables. El tronco de la arteria pulmonar mide 21 mm. No se identifica linfonodos mediastínicos aumentados de tamaño. No se visualizan lesiones óseas destructivas.
Impresión: Nódulos pulmonares de aspecto inespecífico, sin cambios.